Tomografía computada de tórax
Antecedentes: Examen preoperatorio.
Descripción de hallazgos: Tráquea y bronquios permeables. Parénquima pulmonar sin focos de condensación ni nódulos sospechosos. Aorta torácica de trayecto y calibre conservado. Placas de de calcio en el cayado y en menor cuantía en la aorta descendente. Tronco de la arteria pulmonar de calibre normal. Corazón aumentado de tamaño a expensas de las cavidades izquierdas. Calcificaciones gruesas en la válvula aórtica. No se observan adenopatías mediastínicas o hiliares. Colelitiasis como hallazgo incidental.
Impresión: Valvulopatía aórtica. Cardiomegalia. Aterosclerosis aórtica.